Tomografía computada de tórax
Descripción de hallazgos: Se obtuvo buena representación del territorio arterial pulmonar mediante la inyección de medio de contraste endovenoso. Tronco de la arteria pulmonar de calibre normal. Adecuada permeabilidad de las arterias intrapulmonares hasta el nivel subsegmentario. No observo imágenes endoluminales sugerentes de trombo ni de secuelas de tromboembolismo. Las arterias bronquiales son de calibre normal. La aorta torácica es de calibre normal. Corazón de tamaño normal, no hay alteraciones en el pericardio. En el parénquima pulmonar no observo focos de condensación ni masas. Tráquea y bronquios principales permeables. No observo derrame pleural.
Impresión diagnóstica: Examen sin evidencias de tromboembolismo pulmonar.